TC de tórax

Descripción de hallazgos:
Árbol traqueo-bronquial principal permeable. No se observan imágenes de condensación. Nódulos pulmonares en segmento basal posterior del lóbulo inferior derecho (imagen 135) y basal lateral del lóbulo inferior izquierdo (imagen 124), de aproximadamente 4 mm sin cambios significativos respecto a estudio previo. Pequeño nódulo calcificado en lóbulo inferior izquierdo (imagen 131) sin cambios. No se observan otros nódulos mayores de 4 mm. Superficies pleurales y pericardio sin alteraciones. Grandes vasos mediastínicos de calibre trayecto normales. Placas ateromatosas calcificadas en aorta y vasos supraaórticos. Corazón de tamaño normal. Calcificaciones en el anillo valvular mitral. Adenopatías epipericárdicos (2) y cervical inferior, sin cambios. No se observan otros linfonodos mediastínicos aumentados de tamaño. No se observan lesiones óseas ni destructivas en el esqueleto torácico. La imagen de abdomen superior muestra signos de daño hepático y nefrolitiasis izquierda.

Impresión:
Pequeños nódulos pulmonares indeterminados, adenopatías epipericárdicas y cervical izquierda inferior, sin cambios significativos respecto a estudio previo.